TC de tórax

Hallazgos:
Árbol tráqueo-bronquial principal permeable. Defectos de llene en arteria para el lóbulo inferior derecho, ramas segmentarias basales derechas y ramas basal anteromedial y lateral izquierda. Masa heterogénea de adenopatías mediastínicas, entre vena cava superior, arteria pulmonar derecha y bronquio fuente derecho, improntando a este último sin obstruirlo, de 5,9 x 6,3 x 4,89 cm, que comprime e infiltra completamente la vena cava superior a nivel del hilio derecho. El medio de contraste es derivado por colaterales por la presencia de material con densidad partes blandas que obstruye totalmente el tronco braquicefalico derecho, la vena cava superior y parcialmente la vena yugular derecha y subclavia derecha. Además hay dilatación de tronco braquiocefálico izquierdo. Masa de adenopatíca prevascular de 5 x 3 cm Masa de 4,4 x 3,5 x 4 cm en ápice pulmón derecho, espiculada que contacta con pleura e impresiona infiltrar la pared en las partes blandas. Nódulo satélite de 9 mm, espiculado en este mismo lóbulo. Enfisema pulmonar. Parálisis diafragmática derecha No se observa derrame pleural. Corazón de tamaño normal. Edema de la pared torácica.

Impresión diagnóstica:
1. Tumor pulmonar apical derecho, 2. Masa de adenopatías mediastínicas que infiltran la vena cava superior. 3. Trombosis de vena cava superior, yugular, tronco braquicefalico y subclavia derecha. 4. Tromboembolismo pulmonar. 5. Enfisema pulmonar.